Tomografía computada de tórax
Hallazgos: Tráquea y bronquios principales permeables. En el parénquima pulmonar se observan múltiples nódulos pulmonares no calcificados cuyo diámetro fluctúa entre los 2 y 4 mm, uno adyacente a la tráquea en el segmento apical del lóbulo superior derecho, dos en el plano cisural menor a derecha. Uno en el segmento medial del lóbulo medio. Tres nódulos en el segmento basal posterior del lóbulo inferior izquierdo, uno en segmento basal anterior del lóbulo inferior izquierdo paracisural, dos en el segmento basal posterior del lóbulo inferior derecho y uno en el segmento basal lateral del mismo lóbulo. En este mismo segmento se observó el nódulo de mayor tamaño, que corresponde al visible en el estudio previo, mide 10 mm. No observo derrame pleural. Aorta torácica elongada, de calibre normal, finas calcificaciones aórticas y coronarias. Arteria pulmonar de calibre normal. Corazón de tamaño normal. No observo adenopatías mediastínicas. Adenopatías paracardíacas anteriores de 11 mm.
Impresión: Múltiples nódulos pulmonares, aquel que ya era visible en el estudio previo no presenta variaciones significativas, de estimarse clínicamente adecuado se sugiere controlar con tomografía computada de tórax en 6 meses. Adenopatías paracardíacas anteriores.